Tomografía computada de tórax

Hallazgos:
Traquea y bronquios principales permeables. Nódulos de aspecto sólido en el segmento apical y posterior del LSD, que miden de 4mm y 6mm. (imagen 76 y 120). Nódulo sólido de 5 mm en el segmento superior del lóbulo inferior derecho (imagen 188). Nódulo solido de 5 mm en el segmento basal posterior del lóbulo inferior izquierdo (imagen 303). Calcificación de ramas arterias subsegmetarias en el segmento anterior, de 14 mm de longitud. Superficie pleural lisa, sin derrame. Grandes vasos mediastinicos de trayecto y calibre conservado. Corazón de tamaño normal. Pericardio sin alteraciones. Placas de ateroma calcificadas de arco aortico. No observo linfonodos mediastinicos ni hiliares mayores de 10mm Severa espondiloartrosis de columna dorsal. Hernia de diafragmática en el aspecto paraverterbal izquierdo, que mide 42 x 28mm, sin signos de complicación. Colelitiasis

Impresión:
Pequeños nódulos pulmonares de aspecto inespecífico. Hernia de Bochdalek